Hallazgos: Árbol traqueo-bronquial principal permeable. Mínima dilatación bronquial bibasal. No se observa focos de condensación ni nódulos sospechosos. Leve enfisema paraseptal bilateral y trazas de enfisema centrolobulillar. Atelectasias subsegmentarias en língula y lóbulos inferiores. No se observa derrame pleural. Dilatación de aurícula izquierda. Pericardio sin alteraciones. Grandes vasos mediastínicos calibre normal. Placas ateromatosas en la aorta. No se observa linfonodos mediastínicos aumentados de tamaño. Esqueleto torácico sin evidencia de lesiones traumáticas ni destructivas. Tiroides heterogénea. Pequeña hernia hiatal por deslizamiento.
Impresión diagnóstica: Leve enfisema pulmonar. Dilatación de la aurícula izquierda. Ateromatosis aórtica. Hernia hiatal.